TOMOGRAFÍA COMPUTADA DE TÓRAX

DESCRIPCIÓN DE HALLAZGOS:
Árbol tráqueo-bronquial principal permeable. Grandes vasos mediastínicos de trayecto y calibre normal. Los micronódulos con disposición perilinfática predominantemente en LSD, no presentan cambios. Los nódulos de mayor tamaño no han variado. En particular el nódulo del segmento superior del LSD tampoco presenta cambios. No se observa derrame pleural. Adenopatías hiliares bilaterales de hasta 22 mm. Adenopatías mediastínicas en situación paratraqueal inferior derecha y en ventana aortopulmonar de hasta 12 mm. Corazón de tamaño normal.

IMPRESIÓN DIAGNÓSTICA:
Nódulos pulmonares bilaterales sin cambios. Adenopatías hiliares y mediastínicas sin variaciones.